Tomografía computada de tórax
Hallazgos: Tráquea y bronquios principales permeables y de calibre normal. En el parénquima no se observan focos de condensación ni nódulos. Superficies pleurales normales. Arteria subclavia derecha aberrante como variante. Corazón de tamaño normal. No se observa linfonodos hiliares o mediastínicos aumentados de tamaño. No se observa defectos de llene en el territorio vascular pulmonar que sugieran tromboembolismo. Pequeña hernia de Bochdalek posterior derecha con contenido adiposo. Glándulas suprarrenales normales.
Impresión: Examen sin hallazgos significativos.